Hallazgos: Examen técnicamente adecuado, con buen contraste del tronco de la arteria pulmonar y sus ramas. No se observan defectos de llene en el árbol arterial pulmonar compatibles con TEP. Tronco de la arteria pulmonar de 27 mm de diámetro; valor en rango normal. Aorta ascendente de 43 mm de diámetro, aorta descendente de 33 mm de diámetro; ambos valores sobre el límite superior normal. No se observa flap de disección u otras alteraciones. Árbol tráqueo-bronquial principal permeable. Pulmones bien insuflados, sin imágenes de condensación ni nódulos. Tenues atelectasias subsegmentarias de predominio en las bases. Superficies pleurales sin alteraciones. Pericardio sin alteraciones. Linfonodos mediastínicos de tamaño normal. Corazón de tamaño normal. Espondilosis dorsal.
Impresión: Examen negativo para TEP. Dilatación leve de aorta ascendente